Tomografía computada de tórax

Hallazgos:
Árbol traqueobronquial principal permeable, con secreciones en la tráquea. No se observan imágenes de condensación ni nódulos sospechosos. Superficies pleurales y pericardio sin alteraciones. Corazón de tamaño normal Persiste circulación colateral en mediastino superior sin cambios. Ateromatosis aortocoronaria y de trocos supraaórticos. No se identifica linfonodos mediastínicos aumentados de tamaño. Cambios post quirúrgicos del esófago distal. No se identifica lesiones óseas traumáticas ni destructivas. Espondilosis dorsal.

Impresión:
Examen sin evidencias de diseminación torácica.